Informe de TC de tórax
Hallazgos: Signos de disección aórtica con su origen inmediatamente distal a la subclavia izquierda y que se extiende hasta el abdomen, inmediatamente previo a la emergencia de la arteria mesentérica superior, con un amplio orificio de reentrada. El diámetro menor del lúmen verdadero se alcanza en la aorta descendente proximal y mide 2.5 x 1 cm. A este nivel la aorta demuestra dos lúmenes falsos y a distal sólo uno. El diámetro máximo de la aorta descendente es de 4.5 cm. y el diámetro no hay variado significativamente al comparar con estudio previo de enero del 2011. En examen anterior se observaba un tenue flap de disección en la arteria mesentérica que ya no se observa. La pared aórtica se visualiza bien definida y no hay extensión de esta disección hacia los troncos supraaórticos. Corazón de tamaño normal. No se observa derrame pleural ni pericárdico. Tráquea y bronquios permeables y de calibre conservado. En el segmento posterior del lóbulo superior derecho se observa un nódulo de 4 mm. , sin variaciones. Superficies pleurales normales. No se observa linfonodos mediastínicos aumentados de tamaño. Calcificaciones parietales en arterias coronarias.
Impresión: Disección aórtica tipo B con diámetro máximo en aorta descendente de 4.5 cm. Ateromatosis de arterias coronarias. Nódulo pulmonar derecho sin cambios al comparar con estudio anterior.